Tomografía computada de tórax

Hallazgos:
Examen limitado por artefacto de movimiento respiratorio y cardíaco y adquisición en espiración. Árbol traqueo bronquial principal permeable. Patrón en mosaico pulmonar bilateral, con vidrio esmerilado parcheado y algunas áreas de atrapamiento aéreo. Mínimo enfisema paraseptal. No se observa imágenes de condensación. Cuatro nódulos en el lóbulo inferior izquierdo, el mayor de 4 mm, sin cambios respecto a estudio previo (imágenes 210, 215, 218 y 222). No han aparecido otros nódulos. Nódulo calcificado de 3 mm en el segmento anterior del lóbulo superior derecho, benigno (imagen 151). No se observa derrame pleural ni pericárdico. Corazón de tamaño normal. Calcificaciones coronarias, del plano valvular aórtico y del anillo mitral. Grandes vasos mediastínicos de trayecto y calibre normales. Ateromatosis aortica y vasos supraaórticos. Linfonodos retrocrural derecho de 9 mm, paracardiaco derecho de 8 mm y prevascular de 7 mm de diámetro menor, establecen tamaño. Catéter de quimioterapia izquierdo con extremo distal en vena cava superior. Esqueleto torácico sin lesiones traumáticas ni infiltrativas evidentes.

Impresión:
Pequeños nódulos pulmonares del lóbulo inferior izquierdo, de naturaleza indeterminada, sin cambios. Signos de enfermedad de vía aérea pequeña. Ateromatosis cálcica aorto-coronaria.